Hallazgos: Árbol traqueo-bronquial principal permeable. En particular no se observan segmentos estenóticos en la tráquea. Pulmones sin imágenes de condensación ni nódulos sospechosos, con atelectasias subsegmentarias basales izquierdas. Leve derrame pleural izquierdo y laminar a derecha. Corazón de tamaño normal. Grandes vasos mediastínicos de trayecto y calibre normales. No se observan linfonodos mediastínicos aumentados de tamaño. Material de osteosíntesis en columna dorsal media, con fracturas por aplastamiento dorsales multisegmentarias. Imagen redondeada calcificada en el lumen vesicular.
Impresión diagnóstica: Leve derrame pleural izquierdo y laminar derecho. Colelitiasis.